TC DE TÓRAX
HALLAZGOS: Vía aérea central principal permeable. Artefacto de movimiento respiratorio e hipoinsuflación, que limita la interpretación del examen. En este contexto no identifico focos de condensación ni nódulos pulmonares mayores de 6 mm.. Finas bandas atelectásicas en ambas bases pulmonares. Corazón de tamaño normal. Extensas calcificaciones en vasos coronarios. Moderado a severo derrame pericárdico, con densidad líquida y que alcanza un espesor de 25 mm. No se aprecia derrame pleural. Aorta torácica de calibre normal, con calcificaciones parietales. Calcificaciones en vasos supraaórticos. No identifico adenopatías mediastínicas. Cálculos calcificados en vesícula biliar. Imagen nodular densa cortical renal derecha y a una imagen hipodensa con calcificación parietal renal izquierda, que pueden corresponder a quiste con contenido denso y un quiste con calcificaciones parietales respectivamente.
IMPRESIÓN DIAGNÓSTICA: Moderado a severo derrame pericárdico. Extensa ateromatosis de vasos coronarios. Ateromatosis aórtica de vasos supraaórticos. Colelitiasis. Lesiones renales bilaterales, parcialmente caracterizables en este estudio sin contraste.